TC DE TÓRAX
HALLAZGOS: Árbol traqueobronquial principal permeable. No se observa focos de condensación ni nódulos pulmonares sospechosos. Superficie pleural y pericardio sin alteraciones. No se observa derrame pleural ni neumotórax. Grandes vasos mediastínicos de calibre y trayecto normales, permeables. Corazón de tamaño conservado. Calcificaciones coronarias. No se observa linfonodos mediastínicos aumentados de tamaño. No se observa colecciones hemáticas. Esqueleto torácico sin evidencia de lesión destructiva. Leve angulación de la cortical interna del sexto arco costal anterior izquierdo y discontinuidad de la cortical interna del séptimo arco costal anterior izquierdo, sin desplazamiento significativo.
IMPRESIÓN: Pequeñas fracturas no desplazadas de arcos costales anteriores izquierdos.